Hallazgos: Árbol traqueobronquial principal permeables. No se observan focos de condensación. Nódulo sólido de bordes lisos de 7 mm en el segmento anterior del lóbulo superior izquierdo (imagen 101). sin cambios con respecto a estudio previo. No se observan otros nódulos pulmonares. Banda atelectásica subsegmentaria basal posterior izquierda. Superficies pleurales y pericardio sin alteraciones. Corazón de tamaño normal. Grandes vasos mediastínicos permeables. Dilatación aneurismática de aorta ascendente con un diámetro de hasta 46 mm, sin variación significativa. El diámetro del tronco de la arteria pulmonar mide 23 mm. Esqueleto torácico sin lesiones de aspecto infiltrativo ni destructivo evidentes. Foco de enostosis de 3 mm en cuerpo vertebral de T9.
Impresión: Pequeño nódulo sólido del lóbulo superior izquierdo, sin cambios morfológicos. Aneurisma de la aorta ascendente, sin variaciones significativas.